Tomografía computada de tórax
Descripción de hallazgos: Tráquea y bronquios principales permeables. Tubo traqueal bien situado. Derrame pleural bilateral mayor a derecha. En el hemitórax derecho se observa condensación periférica en el lóbulo superior que compromete el segmento apical y condensación con disminución de volumen asociado al derrame del lóbulo inferior. En el pulmón izquierdo ,se visualiza condensación en el segmento lingular y áreas de opacidad en vidrio esmerilado en el segmento anterior y ápicoposterior. Condensación de segmentos basales del lóbulo inferior izquierdo. Aorta de calibre normal. Aumento del diámetro del tronco de la arteria pulmonar (3.2 cm). Reemplazo valvular aórtico y mitral. Discreto derrame pericárdico. No se observan colecciones mediastínicas. Linfonodos levemente aumentados de tamaño, menores de 10 mm.
Impresión: Derrame pleural bilateral mayor a derecha. Condensación en el lóbulo superior derecho, língula y lóbulo inferior izquierdo, que pueden corresponder a un compromiso infeccioso. Cambios post quirúrgicos en el mediastino. Sin evidencias de colecciones. Protésis valvulares.